Hallazgos:
Árbol tráqueo-bronquial principal permeable. No se observa focos de condensación. Opacidades lineales de aspecto atelectásico bibasales. Pequeño nódulo de 3 mm paracisural derecho del lóbulo medio, persiste sin cambios (imagen 167). Nódulo perivascular de 6 mm en lóbulo inferior derecho (imagen 201), en estudio previo medía 4,6 mm. No se observa derrame pleural ni neumotórax. Corazón de tamaño normal. No se observa derrame pericárdico. Grandes vasos mediastínicos de trayecto y calibre conservado. No hay cambios en la discreta prominencia de algunas arterias bronquiales en mediastino medio. No se observan linfonodos mediastínicos ni hiliares aumentados de tamaño. Reservorio pectoral derecho con extremo distal en vena cava superior. Esqueleto torácico sin evidencias de lesión ósea traumática ni destructiva.

Impresión:
Nódulo pulmonar del lóbulo inferior derecho que ha aumentado de tamaño. Resto sin cambios.